Hallazgos:
Se logra adecuado contraste a nivel de arteria pulmonar y ramas segmentarias. No se observan defectos de llene sugerentes de trombos. Arteria pulmonar a nivel de la bifurcación dilatada, mide hasta 36 mm. Cámaras cardiacas de tamaño normal, sin desviación de septo y con relación VD/VI menor a 1. Árbol tráqueo-bronquial principal permeable. Grandes vasos mediastínicos de trayecto y calibre normal, escasas placas cálcicas parietales en arco aórtico. Pulmones bien insuflados, sin imágenes de condensación. Nódulos pulmonares calcificados de 4 mm en el segmento apical y en el segmento lateral del LSD y LID respectivamente. Escasas densidades centrolobulillares en ambos pulmones. Áreas parcheadas de atenuación en mosaico, de predominio en los lóbulos inferiores y en la língula. Foprmaciones quísticas de distintos tamaños, distribuidos al azar en ambos No se observa derrame pleural. No se observa linfonodos mediastínicos aumentados de tamaño. Espondilosis dorsal.

Impresión:
Examen negativo para tromboembolismo pulmonar. Dilatación de la arteria pulmonar, asociado a áreas parcheadas de atenuación en mosaico, compatible con hipertensión pulmonar. Enfermedad quística pulmonar. Por la asociación con atenuación en vidrio esmerilado y las densidades centrolobulillares, cabe plantear la posibilidad de neumonía linfocitica intersticial (LIP). En el diagnostico diferencial considerar: enfermedad de deposito de cadenas livianas, Birt-Hogg Dube. Nódulos pulmonares calcificados, de aspecto benigno.